Hallazgos:
El examen demuestra raíz aórtica de morfología tricúspide, con velos finos no calcificados. Los diámetros de la raíz aórtica son: · Anillo : 21 mm. · Senos : 43 mm. · Unión sino-tubular: 35 mm. · Aorta ascendente : 42 mm (a nivel de la bifurcación de la arteria pulmonar). Arco aórtico de calibre normal, con origen convencional para los troncos supraaórticos. Aorta descendente de calibre normal, sin alteraciones parietales. Corazón de tamaño conservado. No observo adenopatías mediastínicas, hiliares ni supraclaviculares. Traquea y bronquios principales permeables. Pulmones bien insuflados. Sin imágenes de condensación. No hay derrame pleural ni pericárdico. En las imágenes de abdomen superior destaca la presencia de una lesión quística en el hígado, y otra en el cuerpo del páncreas.

Impresión:
Dilatación de la aorta ascendente y de la porción sinusal de la raíz aortica. Lesión focal hepática, sugerente de un quiste. Quiste de cuerpo del páncreas.